Tomografía computada de tórax

Hallazgos:
Arbol traqueobronquial principal permeable. Parénquima pulmonar de evaluación limitada por artefacto de movimiento respiratorio, en estas condiciones se visualiza atelectasia en la base derecha, no se observa focos de condensación. No observo derrame pleural. No observo neumotórax. Sonda enteral por esófago torácico con extremo distal dirigido al abdomen. Aorta y arteria pulmonar de calibre normal, como variante anatómica hay vena cava superior izquierda persistente. Corazón levemente aumentado de tamaño. No hay alteraciones pericárdicas. Cánula de traqueostomía bien posicionada.